HALLAZGOS: Examen técnicamente adecuado, con buena opacificación de la arteria pulmonar y sus ramas. No se observan defectos de llene en el árbol arterial pulmonar compatibles con trombos. Tronco de la arteria pulmonar de 27 mm de diámetro. Cámaras cardiacas de tamaño conservado, con relación VD/VI < 1. Grandes vasos mediastínicos sin alteraciones. Adenopatía cervical inferior derecha de 11 mm de diámetro menor. Superficies pleurales y pericardio sin alteraciones. Árbol traqueo-bronquial principal permeable. Pulmones adecuadamente insuflados, sin imágenes de condensación ni nódulos. Atelectasias bibasales. Esqueleto torácico sin lesiones traumáticas ni infiltrativas evidentes. Múltiples adenopatías axilares bilaterales, de mayor tamaño a derecha, miden hasta 17 mm de diámetro menor.
IMPRESIÓN: Examen sin evidencias de tromboembolismo pulmonar.